Hallazgos: Examen técnicamente adecuado, con buena opacificación de la arteria pulmonar y sus ramas. Defectos de llene hipodensos parciales en la rama para lóbulo superior derecho, con extensión a ramas subsegmentarias, en la rama para el segmento basal posterior y lateral del lóbulo inferior derecho, en rama para el segmento anterior del lóbulo superior izquierdo, en rama para el lóbulo inferior izquierdo, con extensión a ramas segmentarias lingular, basal lateral y posterior. Todos son compatibles con trombos de aspecto agudo. Tronco de la arteria pulmonar de 26 mm de diámetro. Cámaras cardiacas de tamaño conservado, con relación VD/VI < 1. Grandes vasos mediastínicos de trayecto y calibre habitual. No se observan linfonodos mediastínicos aumentados de tamaño. Superficies pleurales y pericardio sin alteraciones. Árbol traqueo-bronquial principal permeable. Pulmones adecuadamente insuflados, sin imágenes de condensación ni nódulos. Lesión ósea focal esclerótica de la cabeza humeral izquierda. En las porciones visibles del abdomen se identifica colecistolitiasis.
Impresión: Tromboembolismo pulmonar agudo bilateral lobar, segmentario y subsegmentario, sin signos de sobrecarga ventricular derecha. Colecistolitiasis. Lesión ósea focal esclerótica de la cabeza humeral izquierda. Se sugiere estudio dirigido.